Tomografía computada de tórax

Descripción de hallazgos:
Árbol traqueo-bronquial principal permeable. Masa de partes blandas, parahiliar inferior, que mide 25 x 16 mm, de menor tamaño que el examen anterior. Envuelve e infiltra la pared de los bronquios intermedio y segmentarios del LM, provocando estenosis luminal y atelectasia obstructiva parcial del segmento lateral, de menor magnitud que el examen anterior. Leve dilatación cilíndrica en el LM, asociadas a opacidades nodulares en vidrio esmerilado, que pueden tener un origen infiltrativo secundario, mejor definidas y de menor número que el examen anterior. No se observa derrame pleural. Pericardio sin alteraciones. Corazón de tamaño normal. Grandes vasos mediastínicos de calibre y trayecto conservado. Tronco de la arteria pulmonar mide 29 mm. Trombo de aspecto crónico, en la vena yugular interna izquierda periférico, no oclusivo, que se extiende a la región proximal de la vena braquiocefálica. Catéter venoso para quimioterapia subclavio izquierdo cuyo extremo distal se encuentra en vena cava superior. Reservorio de quimioterapia en el tejido subcutáneo sobre el músculo pectoral mayor izquierdo. Adenopatías hiliares, subcarinales, paratraqueales inferiores derechas, subaórticas, paraaórticas y prevasculares, de menor tamaño y cantidad que el examen anterior. Adenopatías cervicales inferiores de similar tamaño. Se observa masa de partes blandas en el tercio superior - medio del cuerpo esternal, que mide 27 x 20 x 25 mm. en sus ejes longitudinal, anteroposterior y transverso respectivamente, asociado a fenómenos de osteolisis, que corresponde a un implante secundario, de similar tamaño que el examen previo. Dilatación del esófago toráxico asociado a cambios postquirúrgicos del esófago inferior. Calcificaciones discales de T9 - T10, T10 - T 11 y T11 - T12 de aspecto degenerativo.

Impresión:
Tumor pulmonar parahiliar derecho de menor tamaño, con menor infiltración tumoral local y disminución de la repercusión atelectásica al comparar con el examen anterior. Adenopatías hiliares y mediastínicas de menor tamaño y número. Metástasis esternal sin cambios. Trombosis venosa crónica de vena yugular interna y braquiocefálica izquierda.